Informe de TC de tórax
Hallazgos: Pulmones de volumen conservado. Imágenes de enfisema paraseptal y centroacinar, distribuidas preferentemente en los lóbulos superiores. Densidades reticulares de distribución predominantemente cortical y basal, asociadas a bronquioloectasias por tracción y en algunas zonas asociadas a imágenes de enfisema. Nódulo de 13 mm de diámetro sin calcificaciones. No se observa linfonodos mediastínicos aumentados de tamaño. Densidad plana paracisural de aspecto cicatricial en el segmento superior del lóbulo inferior derecho. El tronco de la arteria pulmonar se observa de calibre normal. Aorta de calibre normal con abundantes placas ateromatosas calcificadas en sus paredes.
Impresión diagnóstica: Enfermedad pulmonar difusa con combinación de fibrosis y enfisema. Nódulo pulmonar del lóbulo inferior derecho. Por el antecedente de tabaquismo y fibrosis pulmonar, considerarlo con alta probabilidad de malignidad.